TC de tórax

Hallazgos:
Árbol traqueo-bronquial principal permeable. Pulmones sin imágenes de condensación ni nódulos sospechosos. Pequeño nódulo calcificado en el lóbulo superior izquierdo, benigno, sin cambios. Superficies pleurales y pericardio sin alteraciones. No se observa derrame pleural. Corazón de tamaño normal. Aorta y arteria pulmonar de calibre normal. No se aprecia adenopatías mediastínicas. Cambios post-quirúrgicos en relación a la pared toracoabdominal izquierda, con resección costal en su aspecto lateral y anterior. Ya no se identifica la masa descrita en relación a ella. No se observa otras lesiones óseas traumáticas ni destructivas.

Impresión:
Cambios postquirúrgicos toracoabdominales izquierdos, sin evidencia de recidiva local.